Descripción de hallazgos: Árbol traqueo-bronquial principal permeable. Tubo traqueal a 32 mm de carina. Pulmones hipoinsuflados. Foco de condensación de los segmentos basales de lóbulo inferior izquierdo. Áreas de ocupación del espacio aéreo y nódulos centrolobulillares en el lóbulo superior izquierdo y língula. Leve cantidad de derrame pleural bilateral de discreta mayor cuantía a izquierda, asociado a fenómenos de atelectasia pasiva. Superficie pleural sin alteraciones. Corazón de tamaño normal. Grandes vasos mediastínicos de calibre normal. Como variante anatómica se aprecia nacimiento de la arteria carótida izquierda del tronco braquiocefálico. Ateromatosis marginal cálcica en del arco aórtico y de vasos supraaórticos. No se observan linfonodos mediastínicos aumentados de tamaño. Tiroides de aspecto heterogéneo y pequeño nódulo en lóbulo tiroideo derecho de 5 mm. Cambios de aspecto degenerativo en articulación glenohumeral derecha, asociado a irregularidad y esclerosis del contorno de la cabeza humeral, lo que podría representar secuela de fracura-osteonecrosis. Sonda enteral avanzada al abdomen. Catéter venoso subclavio izquierdo con extremo distal en aurícula derecha y catéter venoso central yugular derecho con extremo distal en vena braquiocefálica ipsilateral.
Impresión diagnóstica: Foco de condensación de los segmentos basales del LII. Áreas de ocupación del espacio aéreo y nódulos centrolobulillares del LSD y língula de aspecto inflamatorio - infeccioso. Leve cantidad de derrame pleural bilateral, de mayor cuantía a izquierda. Ateromatosis aórtica y de vasos supraaórticos. Tiroides de aspecto heterogéneo con nódulo a derecha. Se sugiere completar estudio con ecografía tiroidea.